TC de tórax

Antecedentes clínicos:
Inmunosupresión secundaria. Histoplasmosis diseminada. Se compara con tomografía del 8 de octubre.

Hallazgos:
Tubo traqueal bien situado. Han disminuido los focos de condensación de los lóbulos inferiores y la condensación del lóbulo superior derecho. Se han resuelto parcialmente las opacidades en vidrio esmerilado centrolobulillar bilaterales. El derrame pleural ha aumentado levemente, sin signos de tabicación. Corazón y grandes vasos sin variaciones. Vías venosas en vena cava y aurícula derecha. Persisten linfonodos mediastínicos levemente aumentados de tamaño. Adenopatías axilares bilaterales sin variaciones significativas. Estructura ósea sin lesiones destructivas o infiltrativas.

Impresión:
Disminución de las condensaciones pulmonares bilaterales. Derrame pleural bilateral de leve mayor cuantía. Adenopatías mediastínicas y axilares sin cambios.